TC de tórax
Hallazgos: Examen técnicamente adecuado, con buena opacificación de la arteria pulmonar y sus ramas. No se observan defectos de llene en el árbol arterial pulmonar compatibles con trombos. Tronco de la arteria pulmonar de 31 mm de diámetro. Cámaras cardiacas de tamaño conservado, con relación VD/VI menor a 1. Superficie pericárdica sin alteraciones. Grandes vasos mediastínicos de tamaño conservados. No se observan linfonodos mediastínicos y axilares aumentados de tamaño. No se observa derrame pleural. Árbol traqueo-bronquial principal permeable. Múltiples focos de condensación y opacidades en vidrio esmerilado, en todos los lóbulos pulmonares, predominantemente periféricos y mayor base hacia las bases. En el esqueleto torácico no se observan lesiones óseas destructivas.
Impresión: Examen sin evidencias de tromboembolismo pulmonar. Neumopatía multifocal, con hallazgo altamente sospechosos de neumonía por COVID 19. Dilatación del tronco de la arteria pulmonar.